TC de tórax
Descripción de hallazgos: Tráquea y bronquios principales permeables. No observo nódulos pulmonares sospechosos. Nódulo del lóbulo inferior derecho, segmento basal medial, mide 3 mm, adosado a la pleura, lo que otorga aspecto benigno. No observo áreas de condensación ni signos de compromiso intersticial. En el mediastino no se demostró masas ni adenopatías. La aorta y la arteria pulmonar son de calibre normal. Corazón de tamaño conservado. Placas ateromatosas mixtas en el arco aórtico y escasas calcificaciones coronarias.
Impresión diagnóstica: Sin evidencias de diseminación torácica de primario conocido. Leve ateromatosis aórtica.